Tomografía computada de tórax

Descripción de hallazgos:
Árbol tráqueo-bronquial principal permeable. Pulmones bien insuflados, sin imágenes de condensación. Atelectasias lineales en lingula y segmentos basales izquierdo. Pequeños granulomas calcificados. No se observa derrame pleural. Grandes vasos mediastínicos de trayecto y calibre normal. Tronco de arteria pulmonar de 23 mm. Corazón de tamaño normal. Discreta cantidad de líquido pericárdico Un linfonodo prevascular y adenopatías mamarias disminuyeron de tamaño. Las adenopatías paracardiacas han disminuido en número con respecto a examen previo. Hay un linfonodo de 6 mm actualmente en esta zona. Reservorio de quimioterapia en hemitórax izquierdo, con extremo inferior del catéter en tronco venoso braquiocefálico izquierdo.

Impresión:
Disminución de tamaño de adenopatías mediastínicas y mamarias.